Hallazgos:
Árbol traqueo-bronquial principal permeable. Pulmones adecuadamente insuflados, sin imágenes de condensación ni nódulos sospechosos. Los dos nódulos calcificados de 2 mm en el segmento anterior y apical del LSD no han mostrado variaciones. Superficies pleurales y pericardio sin alteraciones. Corazón de tamaño normal. Reservorio de quimioterapia infraclavicular izquierdo, con extremo de catéter a nivel de en vena cava superior. Grandes vasos mediastínicos de trayecto y calibre normales. No se observan linfonodos mediastínicos aumentados de tamaño. Nódulo tiroideo izquierdo de 4 mm. sin cambios Esqueleto torácico sin lesiones de aspecto agresivo.

Impresión:
Examen sin cambios significativos respecto a estudio previo.